Tomografía computada de tórax
Hallazgos: Árbol tráqueo-bronquial principal permeable. Grandes vasos mediastínicos de trayecto y calibre normal. Aorta ascendente mide 29 mm, aorta descendente mide 22 mm y tronco de la pulmonar de 22 mm. Pulmones bien insuflados, sin imágenes de condensación. Presenta hacia los segmentos basales un aspecto reticulado y bronquioloectasias por tracción, sin desarrollo de panal. Septos engrosados de predominio escasos. No se observan nódulos. Leve derrame pleural bilateral mayor a izquierda. No se observa linfonodos mediastínicos aumentados de tamaño. Corazón de tamaño normal.
Impresión: No se observa signos de diseminación de enfermedad de base al tórax. Derrame pleural bilateral leve.